Tomografía computada de tórax

Descripción de hallazgos:
Tráquea y bronquios fuentes permeables, de calibre conservado. No se observa foco de condensación, nódulos, derrame pleural ni neumotórax. Aumento de tamaño y densidad del timo, con aspecto de hiperplasia. Persisten las adenopatías supraclaviculares y axilares bilaterales, de menor tamaño y cantidad que en estudio previo. No se observa adenopatías mediastínicas. Corazón de tamaño normal. Sin derrame pericárdico. Grandes vasos mediastínicos de trayecto y calibre normal. El tronco la arteria pulmonar mide 28 mm. Esqueleto torácico sin lesiones traumáticas ni infiltrativas.

Impresión diagnóstica:
Diminución del tamaño y cantidad de las adenopatías axilares y supraclaviculares bilaterales.